TC de tórax
Descripción de hallazgos: Árbol traqueo-bronquial principal permeable. Pulmones sin imágenes de condensación ni nódulos mayores de 4mm. Superficies pleurales y pericardio sin alteraciones. Corazón de tamaño normal. Grandes vasos de calibre y trayecto conservado. Arteria vertebral izquierda nace directamente del arco aórtico, como variante anatómica. No se observa linfonodos mediastínicos mayores de 10 mm. Esqueleto torácico sin lesiones traumáticas ni infiltrativas.
Impresión: Examen sin hallazgos sugerentes de diseminación torácica.